Informe de TC de tórax
Antecedentes: CA de recto. Metástasis pulmonares. Se cuenta con tomografía previa del 19 enero para comparar.
Descripción de hallazgos: Cambios cicatriciales y bronquiectasias en el lóbulo superior derecho, mayores en el segmento posterior, sin cambios. Los nódulos pulmonares no presentan variaciones al comparar con estudio anterior. El mayor de ellos se ubica central en el lóbulo inferior, mide 23 mm (imagen 75). Superficies pleurales normales, sin derrame. Persisten también las adenopatías mediastínicas e hiliares visualizadas previamente, sin cambios de tamaño o morfología. Corazón y grandes vasos sin variaciones. Tiroides de estructura heterogénea y con calcificaciones en su espesor. Estructura ósea sin lesiones.
Impresión: Nódulos pulmonares y adenopatías hiliares - mediastínicas sin cambios al comparar con estudio anterior.